Hallazgos: Arbol traqueobronquial principal permeable. Discreto engrosamiento bronquial segmentario que afecta principalmente los lóbulos inferiores. No se observan de condensación. Nódulos de 5 mm. en el segmento medial del lóbulo medio. Atelectasias subsegmentarias bibasales. Superficie pleural y pericárdica sin alteraciones. Corazón de tamaño normal. Grandes vasos mediastínicos son de calibre y trayecto conservado. Aorta ascendente mide 31 mm, la aorta descendente 25 mm y el tronco de la arteria pulmonar 27 mm. Linfonodos mediastínicos de tamaño normal. Esqueleto óseo sin alteraciones.
Impresión: Nódulo pulmonar derecho de naturaleza indeterminada. Atelectasias subsegmentarias bibasales.